TC de tórax
Antecedentes: Masa epigástrica aspecto neoplásico.
Hallazgos: Tráquea y bronquios permeables. Focos de relleno alveolar bilateral, mayor en los lóbulos inferiores. Enfisema pulmonar centrolobulillar. No se observan masas o nódulos pulmonares. Derrame pleural izquierdo moderado, con densidad rango líquido, con atelectasia pasiva adyacente. No se observan engrosamientos nodulares pleurales con uso de contraste endovenoso. Aorta torácica y arteria pulmonar de calibre conservado. Placas de calcio en la pared aórtica y arterias coronarias. Corazón aumentado de tamaño. Adenopatías mediastínicas de hasta 14 mm. Adenopatía en la cadena mamaria izquierda. Linfonodos cervicales inferiores y axilares normales. En la región media del cuello se observan ganglios aumentados levemente de tamaño, de hasta 10 mm. Estructura ósea sin lesiones destructivas o infiltrativas.
Impresión: Focos de condensación pulmonar bilaterales, moderado derrame pleural izquierdo y adenopatías mediastínicas que pueden estar en contexto de una enfermedad linfoproliferativa. Cardiomegalia. Aterosclerosis aórtica y coronaria.